Tomografía computada de tórax

Hallazgos:
Examen técnicamente adecuado, con buena opacificación de la arteria pulmonar y sus ramas. No se observan defectos de llene en el árbol arterial pulmonar que sugieran trombos. El tronco de la arteria pulmonar es normal, mide 22 mm. Aumento de tamaño del VI. La relación a ventrículo derecho - ventrículo izquierdo, menor a 1. Aorta y calibre normal con placas de ateroma principalmente distribuidas en el cayado. Calcificaciones en arterias coronarias. Linfonodo subcarinal de 8 mm e hiliar derecho de 6 mm. Derrame pleural bilateral. No se observan engrosamientos focales pleurales. Pericardio sin alteraciones. Árbol traqueo bronquial principal permeable. Enfisema paraseptal y centrolobulillar bilateral de predominio en lóbulos superiores. Algunas imágenes reticulares asociada a vidrio esmerilado subpleurales bilaterales. Opacidades nodulares mal definidas en vidrio esmerilado de distribución peribronquial, bilateral mayor a derecha, que miden hasta 20 mm. Signos de fracturas consolidadas costales derechas e izquierdas, y de clavícula derecha. Glándula tiroidea estructura heterogénea con nódulos en su espesor. Quistes renales.

Impresión:
Examen negativo para tromboembolismo pulmonar actual. Cardiomegalia. Derrame pleural bilateral leve. Enfisema centrolobulillar y paraseptal bilateral, asociado a algunos elementos de fibrosis. Opacidades en vidrio esmerilado bilaterales mayor a derecha, con mayor probabilidad de origen inflamatorio. Aterosclerosis aórtica y coronaria. Se sugiere controlar según evolución